TC DE TÓRAX
DESCRIPCIÓN DE HALLAZGOS: Árbol tráqueo-bronquial principal permeable. Grandes vasos mediastínicos de trayecto y calibre normal. Escasas imágenes de enfisema centrolobulillar. Extensa placa pleural basal izquierda con hipoinsuflación del lóbulo inferior ipsilateral. Este lobulo se observa de menor densidad y con vasos de menor calibre posiblemente por vasocontriccion secundaria a la hipoventilación cronica de este lóbulo. Existen líneas irregulares y algunas pequeñas áreas de distorsión de la arquitectura en lóbulo superior e inferior izquierdo. Nódulo en segmento basal lateral del LID de 5 mm y otro en el segmento basal posterior de 7 mm adosado a la superficie pleural. Nodulo de 3 mm en el segmento superior del lobulo inferior izquierdo. No se observa derrame pleural. No se observa linfonodos mediastínicos aumentados de tamaño. Corazón aumentado de tamaño
IMPRESIÓN DIAGNÓSTICA: Escaso enfisema centrolobulillar. Pequeños nodulos pulmonares de naturaleza indeterminada. Nodulo adosado a la superficie pleural de aspecto benigno. Placa pleural calcificada